TC DE TÓRAX
HALLAZGOS: Examen técnicamente adecuado, con buena opacificación de la arteria pulmonar y sus ramas. No se identifican defectos de llene sugerentes de tromboembolismo pulmonar categóricos. Tronco de la arteria pulmonar de 22 mm de diámetro. Cámaras cardiacas de tamaño conservado, con relación VD/VI < 1. Grandes vasos mediastínicos de calibre normal. Ateromatosis aórtica y de vasos supraaórticos. Adenopatías retrocrurales derechas de hasta 21 mm. También se identifica adenopatías cervicales inferiores izquierdas de 13 mm, axilares bilaterales de hasta 12 mm, en cadena mamaria interna derecha de 6 mm, periesofágica de 7 mm y paracardíacas derechas de hasta 6 mm. Derrame pleural bilateral leve, mayor a derecha. Leve derrame pericárdico. Vía aérea principal permeable. Leve engrosamiento bronquial. Mosaico de perfusión pulmonar bilateral, más evidente en los lóbulos superiores, con menor calibre de vasos en las áreas de menor atenuación. No se observan imágenes de condensación ni nódulos sospechosos. Pequeños nódulos calcificados bilaterales de hasta 3 mm, benignos. Atelectasia parcial de lóbulos inferiores, mayor a derecha. Bandas atelectásicas en lóbulo medio. Esqueleto torácico sin lesiones destructivas. Cambios degenerativos de la columna dorsolumbar.
IMPRESIÓN DIAGNÓSTICA: Examen sin evidencia de tromboembolismo pulmonar categórico. Múltiples adenopatías cervicales inferiores, axilares bilaterales, en pared torácica, periesofágica y retrocrurales derechas. Derrame pleural bilateral, mayor a derecha. Leve derrame pericárdico. Signos sugerentes de bronquiolitis constrictiva. Atelectasia parcial de lóbulos inferiores, mayor a derecha. Ateromatosis aórtica y de vasos supraaórticos.